Antecedentes: Neoplasia del seno maxilar.
Hallazgos: Tráquea y bronquios permeables. No se observan focos de condensación ni nódulos mayores 3 mm. Leve disminución de volumen del lóbulo superior derecho en el segmento anterior. Banda parenquimatosa residual en el lóbulo medio. Superficies pleurales normales. Aorta torácica y arteria pulmonar de calibre conservado. Corazón de tamaño normal. Linfonodos hiliares y mediastínicos normales. Estructura ósea sin lesiones. Esteatosis hepática.
Impresión diagnóstica: Examen sin hallazgos sugerentes diseminación en el tórax.